Tomografía computada de tórax
Hallazgos: Tubo endotraqueal cercano a la carina. Catéter con su extremo tal en vena cava superior. No se observa neumotórax ni derrame pleural. Fenómenos atelectásicos en segmento basal posterior de ambos lóbulos inferiores. Sonda transesofágica. Corazón de tamaño normal. Pericardio fino. Ateromatosis aórtica. Enfisema de partes blandas en pared torácica. Escaso neumomediastino